TOMOGRAFÍA COMPUTADA DE TÓRAX

DESCRIPCIÓN DE HALLAZGOS:
Árbol traqueo-bronquial principal permeable. Pulmones hipoinsuflados con atelectasia completa del LID y parcial de ambos lóbulos superiores y LII. No se observan nódulos sospechosos. Derrame pleural bilateral, severo a derecha y moderado a izquierda. Leve a moderado derrame pericárdico. Corazón de tamaño normal. Grandes vasos mediastínicos de trayecto y calibre normales. Ateromatosis cálcica aorto-coronaria y de vasos supraaórticos. Adenopatías paratraqueral inferior izquierda, retrocrural, mamaria interna a izquierda y paraesofágica sin cambios significativos. Barras de fijación con tornilos transpediculares entre los segmentos T9 y L1. Lesión lítica agresiva con componente de partes blandas en el cuerpo vertebral de T11 sin cambios. El resto de lesiones líticas en relación al esqueleto torácico se mantienen sin variaciones. Reservorio de quimioterapia en hemitórax derecho, con catéter venoso central con extremo distal en aurícula derecha.

IMPRESIÓN:
Atelectasia completa del LID y parcial de ambos lóbulos superiores y LII. Derrame pleural bilateral, severo a derecha y moderado a izquierda. Leve a moderado derrame pericárdico Adenopatías mediastínicas y lesiones líticas compatibles con implantes secundarios sin cambios significativos. Ateromatosis aorto-coronaria y de vasos supraaórticos.